Hallazgos: Vía aérea central principal permeable. Escasa cantidad de secreciones traqueales. No se observan imágenes de condensación. Persisten nódulos sólidos en las siguientes distribuciones: - Subpleural del segmento posterior del LID (Imagen 241), de 9 mm, de mayor tamaño que examen anterior (Previo 6mm). - Del segmento basal lateral del LII (Imagen 258), de 4 mm, sin variaciones significativas. - Del segmento superior del LID (Imagen 189), de 7 mm, de leve mayor tamaño que estudio anterior (Previo 5 mm). - Del segmento anterior del LSD (Imagen 145), de 6 mm, de leve mayor tamaño que estudio anterior (Previo 5 mm). - Del segmento superior del LII (Imagen 172), de 2 mm, sin cambios. - Del segmento apical posterior del LSI (Imagen 136), de 3 mm, de leve mayor tamaño (Previo 2 mm). - Nódulo sólido de 4 mm en el LSI (Imagen 112), que medía 2 mm. No se observan otros nódulos en este estudio. Superficies pleurales y pericardio sin alteraciones. Corazón de tamaño normal. Calcificaciones coronarias sin variaciones. Grandes vasos mediastínicos de trayecto y calibre normales. Ateromatosis aórtica cálcica. No se observan linfonodos mediastínicos aumentados de tamaño. Persisten pequeñas lesiones osteolíticas de bordes escleróticos de las costillas 5 y 6 izquierdas e imagen osteoblástica en el quinto arco costal anterior izquierdo, sin cambios. Reservorio de quimioterapia en región pectoral izquierda con catéter con extremo distal en vena cava superior.
Impresión diagnóstica: Nódulos sólidos pulmonares bilaterales de leve mayor tamaño que estudio anterior. Ateromatosis aortocoronaria calcificada, sin cambios.